INFORME DE TC DE TÓRAX

HALLAZGOS:
Árbol tráqueo-bronquial principal permeable. No se observa imágenes de condensación. Nódulo pulmonar sólido de 6 mm en segmento basal lateral del lóbulo inferior izquierdo, que no ha variado de tamaño respecto a examen previo. No se observa derrame pleural ni neumotórax. Grandes vasos mediastínicos de trayecto y calibre normales. No se observa linfonodos mediastínicos aumentados de tamaño. Corazón de tamaño normal. Imágenes hipodensas hepáticas de hasta 6 mm de aspecto quístico. Hernia diafragmática posterior bilateral con contenido adiposo. Pequeña hernia hiatal con contenido adiposo.

IMPRESIÓN DIAGNÓSTICA:
Nódulo pulmonar izquierdo estable en tamaño.